TC DE TÓRAX

DESCRIPCIÓN DE HALLAZGOS:
Vía aérea principal permeable, con leve engrosamiento de las paredes bronquiales bilateral. No se observa imágenes de condensación. Tenues opacidades en vidrio esmerilado pulmonares pulmonares bilaterales, de predominio en el lóbulo inferior izquierdo. Fenómenos de atrapamiento aéreo en estudio en espiración. Nódulos pulmonares calcificados en lóbulo medio, benignos. Nódulos pulmonares bilaterales de hasta 4 mm, algunos de ellos paracisurales. Hay un nódulo de 6 mm lingular inferior (img 174). No se observa derrame pleural ni neumotórax. Grandes vasos mediastínicos de trayecto y calibre normales. Corazón de tamaño conservado. No se observan linfonodos mediastínicos mayores de 10 mm. Algunos linfonodos mediastínicos y en hilio derecho calcificados. Fracturas costales de aspecto antiguo del 2° al 6° arco costal posterior derecho. Aerobilia.

IMPRESIÓN:
Signos sugerentes de enfermedad de la vía aérea. Pequeños nódulos pulmonares bilaterales de naturaleza indeterminada. Nódulos pulmonares y ganglios hiliares calcificados, sugerente de enfermedad granulomatosa antigua. Fracturas costales antiguas derechas. Aerobilia.